Informe de TC de tórax
Hallazgos: Vía aérea principal permeable. No se observa focos de condensación. Bronquiectasias varicosas en el segmento posterior del lóbulo superior derecho y segmento superior del lóbulo inferior derecho, en el lóbulo superior asociadas a bandas parenquimatosas y disminución de volumen. Nódulo pulmonar sólido de 5 mm en el segmento apical del lóbulo superior derecho (imagen 51). Otro nódulo sólido con broncograma aéreo en el segmento basal lateral del lóbulo inferior derecho 9 mm (imagen 151). Patrón de atenuación en mosaico pulmonar principalmente los lóbulos superiores, con menor número estructuras vasculares en las áreas hipodensas. Algunas densidades centrolobulillares periféricas en los lóbulos superiores. Superficie pleural sin lesiones, no se observa derrame. Grandes vasos mediastínicos permeables y de calibre conservado, con algunas placas de ateroma parietales aórticas parcialmente calcificadas con superficie irregular en aorta descendente. Corazón de tamaño conservado, sin derrame pericárdico. Calcificaciones en arterias coronarias. Aumento de tamaño de la glándula tiroides, especialmente del lóbulo izquierdo, con nódulos bilaterales, el lóbulo izquierdo se extiende al mediastino superior y determina desplazamiento de la tráquea hacia la derecha. No se observa adenopatías. Pequeña hernia hiatal por deslizamiento. No se observa lesiones óseas destructivas. Hemangiomas en cuerpos vertebrales.
Impresión: Nódulos pulmonares derechos de naturaleza indeterminada. Bronquiectasias y cambios cicatriciales pulmonares derechos. Signos de bronquiolitis constrictiva. Ateromatosis aortocoronaria. Bocio nodular de predomino izquierdo. Pequeña hernia hiatal por deslizamiento.